DESCRIPCIÓN DE HALLAZGOS:
Examen técnicamente adecuado, con buena opacificación de la arteria pulmonar y sus ramas. No se observan defectos de llene en el árbol arterial pulmonar compatibles con trombos. Tronco de la arteria pulmonar de 33 mm de diámetro. Cámaras cardiacas de tamaño conservado, con relación VD/VI < 1. Ateromatosis aórtica, supraaórtica y calcificaciones coronarias. No se observan linfonodos mediastínicos aumentados de tamaño. Derrame pleural izquierdo loculado en el seno costofrénico posterior de 47 x 18 x 70 mm de paredes hiperdensas, que puede estar en el contexto de cambios post pleurodesis. Mínimo derrame pleural derecho, Derrame pericárdico laminar Árbol traqueo-bronquial principal permeable. Focos de condensación y vidrio esmerilado asociado a engrosamiento septal multifocales Atelectasia cicatricial del lóbulo superior izquierdo sin cambios. Enfisema de predominio centrolobulillar de predominio en las regiones superiores sin cambios. Pequeña hernia hiatal, sin cambios. Nódulo tiroideo izquierdo de 8 mm, sin cambios. Lesiones óseas sin variaciones. Elementos de fijación en cuerpos vertebrales T8-T9 y T11-T12.

IMPRESIÓN DIAGNÓSTICA:
Examen sin evidencias de tromboembolismo pulmonar. Opacidades pulmonares multifocales posiblemente de naturaleza inflamatoria infecciosa Derrame pleural bilateral leve tabicado a izquierda ¿post pleurodesis?.